Tomografía computada de tórax

Descripción de hallazgos:
Árbol tráqueo-bronquial principal permeable. Ha desaparecido la imagen lineal intraluminal del bronquio del segmento apical del lobulo superior derecho y una rama subsegmentaria . Pulmones bien insuflados. Se observa banda cicatricial en segmento apicoposterior de lóbulo superior izquierdo, asociada a bronquiectasias por tracción. Han desaparecido las imágenes de vidrio esmerilado del lobulo superior derecho. Se identifica varios nódulos pulmonares menores de 4 mm de diámetro, muchos de ellos periféricos o adosados a las cisuras pleurales. No presentan cambios con respecto a examen previo. Nódulo calcificado de 3mm de diámetro en el segmento posterior del lóbulo superior izquierdo Quiste de paredes finas de 11mm de diámetro, subpleural en segmento apicoposterior del lobulo superior izquierdo No se observa derrame pleural. Grandes vasos mediastínicos de trayecto y calibre normal. Aorta con calcificaciones parietales No se observa linfonodos mediastínicos aumentados de tamaño. Corazón de tamaño normal. Estructura ósea sin alteraciones

Impresión:
Han desaparecido las imágenes en vidrio esmerilado y la imagen endobronquial del lobulo superior derecho, que posiblemente correspondían a sangre y coagulo respectivamente. Nódulos pulmonares de naturaleza indeterminada, estables en tamaño, Nódulo calcificado de aspecto benigno Quiste pulmonar